Informe de TC de tórax

Antecedentes clínicos:
Daño hepático crónico. Hepatocarcinoma tratado . Se compara con examen previo de enero del 2019.

Descripción de hallazgos:
La banda densa y el nódulo sólido de 8 mm de diámetro en el segmento apicoposterior de lóbulo superior izquierdo (imagen 69 y 74 respectivamente), no presentan cambios. Bandas atelectásicas subsegmentarias en el lóbulo medio y lóbulos inferiores. Grandes vasos mediastínicos de trayecto y calibre normales. No se observa linfonodos mediastínicos aumentado de tamaño. Corazón de tamaño normal. Pericardio fino. Varices esofágicas.

Impresión diagnóstica:
Nódulo sólido del lóbulo superior izquierdo, estable en tamaño.